TC de tórax
Antecedentes clínicos: Neumonía multifocal. Síndrome febril agudo. Tos seca. Se dispone de Angio TAC de tórax de 2013.
Descripción de hallazgos: Vía aérea central principal permeable. Algunas secreciones traqueales escasas. Focos de opacidad en vidrio esmerilado que comprometen predominantemente la periferia del lóbulo superior izquierdo y el lóbulo inferior derecho. Además existen otros pequeños focos de condensación periféricos y bandas parenquimatosas paralelas a la superficie pleural en estos mismos lóbulos así como otros focos más pequeños por ejemplo en el segmento posterior del lóbulo superior derecho, segmento lateral del LM y en segmentos basales posterior y anteromedial del LII. Algunas imágenes de aspecto quístico aéreo y dilatación bronquial en lóbulo superior izquierdo, en relación a las imágenes de condensación y vidrio. Nódulos sólidos de 3 mm en segmentos lateral del lóbulo medio y anterior del lóbulo superior derecho, que no han variado respecto a estudio de 2013, benignos. Corazón de tamaño normal. Calcificaciones en vasos coronarios. Aorta torácica de calibre conservado, con moderada calcificación parietal del arco y leve en segmento descendente. Calcificaciones en troncos vasculares supraaórticos. Tronco de la arteria pulmonar de calibre normal. Superficies pleurales y pericardio sin alteraciones. Linfonodos mediastínicos menores de 10 mm. Esqueleto torácico sin lesiones agresivas.
Impresión: Opacidades pulmonares multifocales de aspecto inflamatorio infeccioso. El predominio periférico y las características de los focos de condensación plantean considerar neumonía covid 19. Ateromatosis aórtica, coronaria y de vasos supraaórticos